Hallazgos:
Árbol traqueo-bronquial permeable. Impactaciones mucosas en vía aérea periférica. No se observa imágenes de condensación. Dos nódulos sólidos de 3 mm en el segmento basal anteromedial del LII (imagen 200 y 243 respectivamente), sin cambios. Nódulos triangulares de 3 mm en cisura mayor izquierda, visto en examen previo. Nódulos calcificados en LSD, benignos. Superficie pleural y pericardio sin alteraciones. Corazón de tamaño normal. Grandes vasos de trayecto y calibre normal. Linfonodos mediastínicos de tamaño menor a 10 mm. No se observa lesiones óseas destructivas.

Impresión diagnóstica:
Pequeños nódulos pulmonares izquierdos sin cambios significativos.